Informe de TC de tórax

Descripción de hallazgos:
Se obtiene contraste adecuado de la arteria pulmonar. Tronco de la arteria pulmonar discretamente aumentada de calibre (3.1 cm). Imagen de trombo no oclusivo en rama segmentaria apical y anterior del lobulo superior derecho y arteria del lobulo medio. Cámaras cardiacas de tamaño normal. Relación VD/VI menor a 1. Extenso derrame pleural bilateral, con atelectasia pasiva secundaria en ambos lóbulos inferiores. Banda atelectásica en el segmento lingular inferior y en el lóbulo medio. Árbol traqueo-bronquial principal permeable. Tubo endotraqueal en posición adecuada. Las estructuras vasculares mediastínicas de configuración habitual. No se observa linfonodos mediastínicos aumentados de tamaño. Reflujo de medio de contraste a vena cava inferior que puede estar en el contexto de insuficiencia cardiaca. Importante ascenso del diafragma secundario a ascitis de gran cuantía.

Impresión diagnóstica:
Tromboembolismo pulmonar segmentario, sin signos categóricos de sobrecarga ventricular derecha. Extenso derrame pleural bilateral y ascitis , con atelectasia pasiva en los lobulos inferiores, medio y língula.